Tomografía computada de tórax
Hallazgos: Árbol tráqueo-bronquial principal permeable. Pulmones sin imágenes de condensación, nódulos mayores de 4 mm o signos de enfermedad intersticial. Cambios cicatriciales en los lóbulos superiores, en las regiones apicales. No se observa derrame pleural. Tronco de la arteria pulmonar de calibre normal. Placas de ateroma calcificadas aórticas, en troncos supraaórticos y arterias coronarias. Corazón de tamaño normal. Pericardio sin alteraciones definidas. No se observan linfonodos mediastínicos aumentados de tamaño. Esófago dilatado, con contenido en su interior, sin engrosamientos parietales.
Impresión: Dilatación esofágica, en el contexto de su enfermedad de base. Ateromatosis aórtica y coronaria.